Hallazgos:
El nódulo pulmonar izquierdo impresiona haber aumentado levemente de tamaño al comparar con estudios previos. Su diámetro máximo es de hasta 5 mm y media hasta 3 mm en los controles anteriores. El año 2013 medía 2 mm. No se observan otros nódulos o focos de condensación. Grandes vasos del mediastino y corazón sin cambios. No se identifican adenopatías hiliares o mediastínicas. Estructura ósea conservada.

Impresión:
Pequeño nódulo pulmonar izquierdo de leve mayor tamaño que en estudios previos.